Informe de TC de tórax
Hallazgos: Árbol traqueo-bronquial principal permeable. Opacidad reticular hacia lóbulo medio, lóbulo superior derecho, segmento anterior del lóbulo superior izquierdo, con bronquiolectasias por tracción. Focos de relleno alveolar peribroncovasculares en ambos campos pulmonares, predominantemente en el lóbulo superior derecho, lóbulo medio, língula y lóbulo inferior izquierdo, en este último confluentes, con tendencia a formar focos de condensación, asociado a opacidades en vidrio esmerilado difusas. No se observan nódulos pulmonares de carácter sospechoso ni cavitaciones. Superficies pleurales y pericárdicas sin alteraciones. Corazón de tamaño conservado. Tronco la arteria pulmonar prominente, mide hasta 33 mm de diámetro. El resto de los grandes vasos mediastínicos de calibre y trayecto normales, con placas de ateromas calcificadas en el arco aórtico y origen de los vasos supraaórticos. Dilatación de la arteria bronquial derecha. Múltiples adenopatías mediastínicas e hiliares bilaterales, algunas de ellas con calcificaciones. Esqueleto torácico sin lesiones traumáticas ni infiltrativas evidentes.
Impresión: Múltiples focos de relleno alveolar y opacidades en vidrio esmerilado difusas bilaterales con adenopatías mediastínicas, en un contexto inflamatorio - Infeccioso. Plantea dentro de los diagnósticos diferenciales TBC activa o sobreinfección. Calcificaciones en adenopatías mediastínicas que pueden estar en contexto de neumoconiosis. Signos de enfermedad intersticial difusa. Prominencia del tronco de la arteria pulmonar, lo que puede estar en contexto de hipertensión pulmonar. Ateromatosis aórtica. Controlar.